TC de tórax
Hallazgos: Árbol traqueo-bronquial principal permeable. No se observa foco de condensación ni nódulos pulmonares. Bandas atelectásicas subsegmentarias lingular y en lóbulo medio. Leve enfisema centrolobulillar. No se observa derrame pleural ni pericardio. Corazón de tamaño normal. Grandes vasos mediastinicos de calibre conservado. No se observan linfonodos mediastinicos mayores de 10 mm. En el esqueleto torácico no se observan lesiones óseas destructivas. Cambios degenerativos en la columna dorsal. Nódulo tiroideo izquierdo de 3 mm.
Impresión: Examen sin evidencia de diseminación torácica. Enfisema pulmonar